TC de tórax
Hallazgos: Árbol traqueo-bronquial principal permeable. Pulmones sin imágenes de condensación. Los múltiples nódulos pulmonares sólidos bilaterales se mantienen estables en número y distribución, y algunos de ellos han aumentado levemente de tamaño. A modo de ejemplo, el nódulo de mayor tamaño del segmento medial del LID mide 8 mm (previamente 6 mm, imagen 190). Una lesión puntiforme del lóbulo superior derecho que medía menos 2 mm actualmente mide 4 mm (imagen 118). Además se han hecho evidentes otros nódulos, no mayores de 3 mm en este control. No ha aparecido derrame pleural ni pericárdico. Corazón de tamaño normal. Grandes vasos mediastínicos de calibre normal. No se observa linfonodos mediastínicos aumentados de tamaño. Linfonodo laterocavo de 5 mm, sin cambios. Esqueleto torácico sin lesiones óseas destructivas ni infiltrativas evidentes. Reservorio de quimioterapia pectoral derecho, con catéter cuyo extremo distal se ubica en la aurícula derecha.
Impresión diagnóstica: Múltiples nódulos pulmonares bilaterales de mayor tamaño.